TC DE TÓRAX
DESCRIPCIÓN DE HALLAZGOS: Árbol traqueobronquial principal permeable. No se observa foco de condensación ni nódulos sospechosos. Leve derrame pleural bilateral laminar. Asocia la presencia de atelectasias subsegmentarias predominantemente segmentos posteriores de ambos campos pulmonares. Pericardio sin alteraciones. Corazón de tamaño normal. Tronco de la arteria pulmonar mide 31mm. Restantes grandes vasos mediastínicos de calibre y trayecto conservado. Placas ateromatosas hipodensas aórticas de aspecto polipoideo en cayado aórtico y otras de superficie irregular en aorta torácica descendente. Escasas calcificaciones en aorta ascendente. No se observa linfonodos mediastínicos ni hiliares aumentados de tamaño. Esqueleto torácico sin lesiones de aspecto traumático ni infiltrativo evidentes. Hernia hiatal por deslizamiento. Catéter venoso yugular derecho con extremo distal en la vena cava superior. Signos de trombosis crónica de la vena yugular derecha. Catéter cursando por el espesor del tejido subcutáneo de la pared torácica derecha. Calcificaciones en el espesor del tejido mamario derecho.
IMPRESIÓN DIAGNÓSTICA: Derrame pleural bilateral laminar y atelectasias subsegmentarias bilaterales. Ateromatosis aórtica. Aumento de calibre del tronco de la arteria pulmonar. Hernia hiatal.